Hallazgos:
Árbol tráqueo-bronquial principal permeable. Grandes vasos mediastínicos de trayecto y calibre normal. Arteria pulmonar mide 21mm de diámetro. Pulmones bien insuflados, sin sombras de condensación Persisten sin cambios los 2 nódulos lineales subpleurales derechos en relación a cisuras mayor y menor. No se observan nuevos nòdulos. No se observa derrame pleural ni neumotorax . No se observa linfonodos mediastínicos aumentados de tamaño. Corazón de tamaño normal.

Impresión:
Pequeños nódulos de aspecto benigno. Resto de la exploracion sin cambios significativos.